Hallazgos: Tráquea y bronquios permeables, de calibre conservado. Leve enfisema de predominio paraseptal. Cambios cicatriciales apicales bilaterales. No se observan focos de condensación. Nódulo de 4 mm en el lóbulo superior izquierdo (imagen 166). Dos nódulos de 3 mm en el pulmón derecho (imagen 64 y 201). Linfonodo intracisural derecho. Superficies pleurales normales. Aorta torácica y arteria pulmonar de calibre conservado. Corazón de tamaño normal. No se observan adenopatías hiliares o mediastínicas. Linfonodos cervicales inferiores y axilares normales. Estructura ósea sin lesiones destructivas o infiltrativas.
Impresión diagnóstica: Pequeños nódulos pulmonares de naturaleza indeterminada. Enfisema pulmonar.